Informe de TC de tórax

Descripción de hallazgos:
Árbol traqueo-bronquial principal permeable. Pulmones adecuadamente insuflados, sin imágenes de condensación ni nódulos sospechosos. Superficies pleurales y pericardio sin alteraciones. Corazón de tamaño normal. Aorta y arteria pulmonar de calibre normal. No se observa adenopatías mediastínicas. Esqueleto torácico sin lesiones traumáticas ni infiltrativas evidentes. Foco esclerótico de 5 mm en el cuerpo de T9, de aspecto no agresivo. Prótesis mamarias bilaterales.

Impresión:
Examen sin evidencias de diseminación torácica de su primario conocido.